TOMOGRAFÍA COMPUTADA DE TÓRAX

HALLAZGOS:
Examen técnicamente adecuado, con buena opacificación de la arteria pulmonar y sus ramas. No se observan defectos de llene en el árbol arterial pulmonar compatibles con trombos. Tronco de la arteria pulmonar de 23 mm. de diámetro. Cámaras cardiacas de tamaño conservado, con relación VD/VI <1. Ateromatosis cálcica de la aorta torácica. Leve neumomediastino con burbujas de gas en mediastino anterior. No se observan linfonodos mediastínicos aumentados de tamaño. Árbol traqueo-bronquial principal permeable. Secreciones mucosas en bronquio derecho. Alteración de la arquitectura pulmonar caracterizada por focos de condensación organizado, retractiles asociados a opacidades en vidrio esmerilado y bronquiectasias, bilaterales, con mayor compromiso de aéreas periféricas y de predominio en lóbulo superior derecho y lóbulos inferiores. El segmento anterior del lóbulo superior derecho se observa una pequeña imagen con contenido líquido y gas periférica, de 20 mm que podría corresponder un absceso pulmonar con mayor probabilidad. No se observa derrame pleural. Esqueleto torácico sin lesiones traumáticas ni infiltrativas evidentes. Sonda enteral con extremo distal en yeyuno. Imagen cálcica en ambos riñones sugerente de litiasis.

IMPRESIÓN:
Examen negativo para TEP. Neumomediastino leve. Focos de neumonía organizada y opacidades de vidrio esmerilado , en contexto de proceso inflamatorio/infeccioso. La imagen periférica en relación a lóbulo superior derecho impresiona como absceso pulmonar, se sugiere controlar. Ateromatosis aortica. Litiasis renal .